TC de tórax

Hallazgos:
Resección parcial del quinto al séptimo arco costal izquierdo. Arbol traqueo bronquial principal permeable. Atelectasia subsegmentarias basales izquierdas. No se observan imágenes de condensación. Numerosos nódulos pulmonares bilaterales de hasta 8 mm. Dos nódulos subpleurales que captan tras la administración de contraste, adyacente al sitio de resección de 8 mm, (imagen 52) y 8.4 mm (imagen 87). Leve derrame pleural izquierdo. Al menos tres masas pleurales paraaórticas superiores, la mayor de 37x 34 mm, que presentan calcificaciones y realce heterogéneo predominantemente hipodenso, una de ellas sin un claro plano de clivaje con las estructuras vasculares (subclavia izquierda) Adenopatía mediastínica prevascular y supraesternal de hasta 28 mm. Corazón de tamaño normal. No se observa derrame pericárdico. Grandes vasos mediastínicos de trayecto conservado. No se observan lesiones óseas destructivas en el resto del esqueleto torácico.

Impresión diagnóstica:
Cambios post quirúrgicos en pared costal izquierda. Masas y nódulos pleurales de aspecto metastásico. Numerosos nódulos pulmonares, que pueden corresponder a implantes secundarios. Leve derrame pleural izquierdo.